INFORME DE TC DE TÓRAX
HALLAZGOS: Estudios con artefactos de movimiento. Árbol traqueobronquial principal permeable. Sin imágenes de condensación ni nódulos pulmonares. Pequeña banda atelectásica subsegmentaria basal anteromedial del LII. Superficies pleurales y pericardio sin alteraciones. Corazón de tamaño normal. Grandes vasos mediastínicos de trayecto y calibre normales. No se observa linfonodos mediastínicos aumentados de tamaño. Esqueleto torácico sin lesiones infiltrativas. Espondilosis dorsal media.
IMPRESIÓN DIAGNÓSTICA: Examen sin hallazgos sugerentes de diseminación en el tórax.